Tomografía computada de tórax
Hallazgos: Numerosos nódulos pulmonares sólidos bilaterales (al menos 14), el mayor de aproximadamente 7 mm de diámetro en el segmento apical de LSD (imagen 35). No se observa linfonodos mediastínicos aumentados de tamaño. Estructuras vasculares mediastínicas de trayecto y calibre normal. Tráquea y bronquios principales permeables. Corazón de tamaño normal. Pericardio fino. No se observa derrame pleural.
Impresión diagnóstica: Nódulos pulmonares bilaterales, compatibles con metástasis.